TC de tórax

Hallazgos:
Examen con artefactos de movimiento y falta de inspiración, lo que dificulta la interpretación. Sonda de alimentación enteral avanzada hasta fondo gástrico. Árbol traqueo bronquial principal permeable. Moderado derrame pleural a izquierda, asociado a focos de condensación periférico principalmente en lóbulo inferior izquierdo, de aspecto atelectásico. Se aprecian imágenes hiperdensas en la periferia del lóbulo inferior izquierdo, compatible con calcificaciones. Nódulo pulmonar en segmento posterior del lóbulo superior derecho de 7 mm adyacente a la cisura mayor. Grandes vasos mediastínicos de calibre y trayecto conservado, con placas de ateromas calcificada a nivel de la aorta. Se observan calcificaciones en anillo valvular aórtico, a nivel coronario. No se observan adenopatías mediastínicas ni hiliares. Espondilosis torácica. Corazón de tamaño conservado.

Impresión:
Moderado derrame pleural izquierdo, asociado a condenaciones atelectásicas. Nódulo pulmonar en el segmento posterior del lóbulo superior derecho de aspecto indeterminado. Ateromatosis cálcica aórtica y de arterias coronarias. Valvulopatía aórtica.